Tomografía computada de tórax

Hallazgos:
Árbol traqueo-bronquial principal permeable Pulmones hipoinsuflados. No se identifican imágenes de condensación ni nódulos pulmonares sospechosos. Superficies pleurales y pericardio sin alteraciones. Corazón de tamaño normal. Grandes vasos mediastínicos de calibre conservados. Ateromatosis parcialmente calcificada del arco y aorta descendente. Arteria subclavia izquierda aberrante como variante anatómica. Vasos supraaórticos elongados, con placas ateromatosas parcialmente calcificadas. No se identifican linfonodos mediastínicos mayores de 10 mm. Linfonodos calcificados subcarinal e hiliar derecho. Esqueleto torácico sin lesiones óseas traumáticas ni destructivas evidentes. Cambios degenerativos de la columna dorsal. Leve dilatación esofágica.

Impresión diagnóstica:
Estudio sin evidencia de diseminación torácica de primario conocido. Ateromatosis aórtica y de vasos supraaórticos.